TC de tórax
Hallazgos: Árbol traqueo-bronquial principal permeable. Pulmones hipo insuflados. Se observan múltiples opacidades en vidrio esmerilado bilaterales asociadas a bronquiolectasias por tracción y algunas áreas de panalización, de discreto predominio en ambas bases. Leve derrame pleural laminar bilateral. No hay neumotórax. Corazón aumentado de tamaño. Extenso derrame pericárdico. Grandes vasos mediastínicos de trayecto y calibre normales. Se observa ateromatosis cálcica de la aorta y de arterias coronarias. Adenopatías paratraqueales derechas de hasta 14 mm.
Impresión: Hallazgos compatibles con fibrosis pulmonar bilateral, sin imágenes típicas de UIP. Extenso derrame pericárdico. Leve derrama pleural laminar bilateral. Adenopatías paratraqueales derechas. Ateromatosis cálcica de la aorta y de arterias coronarias.